TC de tórax
Hallazgos: Árbol tráqueo-bronquial principal permeable. Leve dilatación y engrosamiento bronquial en lóbulos superiores, mayor a derecha. No se observa imágenes de condensación ni nódulos mayores a 4 mm. Pequeño nódulo de 2 mm en el segmento basal posterior del lóbulo inferior derecho (imagen 222), sin variaciones. Superficies pleurales y pericardio sin alteraciones. Corazón de tamaño normal. Grandes vasos mediastínicos de calibre y trayecto normales. No se observa linfonodos mediastínicos aumentados de tamaño. Esqueleto torácico sin lesiones traumáticas ni infiltrativas. Leve disminución de altura de cuerpos vertebrales dorsales medios, con espondilosis.
Impresión: Examen sin signos de diseminación intratorácica.